Tomografía computada de tórax

Hallazgos:
Se obtiene contraste adecuado de la arteria pulmonar y sus ramas hasta nivel segmentario. No se identifican defectos de llene sugerentes de trombo. Tronco de la arteria pulmonar de calibre normal. Cámaras cardíacas de tamaño normal. Relación VD/VI menor a 1. Calcificaciones en arterias coronarias. Escasas imágenes de enfisema paraseptal en los lóbulos superiores. Aorta ascendente discretamente dilatada. Placas calcificadas en las paredes aórticas. Pequeños linfonodos mediastínicos calcificados.

Impresión:
Sin evidencia de tromboembolía pulmonar. Ateromatosis cálcica aórtica y coronaria. Enfisema leve